Tomografía computada de tórax
Hallazgos: Árbol traqueo-bronquial principal permeable. Sin imágenes de condensación. Nódulo de 6 mm (imagen 225) poligonal, ubicado en el segmento basal anterior del lóbulo inferior derecho, adosado a la cisura, con aspecto de linfonodo intrapulmonar, sin cambios. No se observa nódulos sospechosos. Grandes vasos mediastínicos de trayecto y calibre normales. Calcificaciones de pared aórtica a nivel de cayado. Corazón de tamaño normal. Calcificaciones coronarias. No se observa derrame pericárdico. No se observa linfonodos mediastínicos aumentados de tamaño. Espondilosis dorsal. Reservorio de quimioterapia subcutáneo pectoral derecho con catéter con extremo distal en vena cava superior.
Impresión: Sin evidencias de diseminación secundaria. Ateromatosis aortocoronaria.